Informe de TC de tórax
Descripción de hallazgos: Examen técnicamente adecuado, con buena opacificación de la arteria pulmonar y sus ramas. No se observan defectos de llene en el árbol arterial pulmonar compatibles con trombos. Tronco de la arteria pulmonar de 23 mm de diámetro. Cámaras cardiacas de tamaño conservado, con relación VD/VI < 1. Ateromatosis aórtica y de vasos supraaórticos. En particular la arteria carótida común izquierda presenta una placa hipodensa en su origen, sin estenosis significativa. El resto de los grandes vasos mediastínicos no presentan alteraciones significativas. Ateromatosis de vasos viscerales abdominales, en particular en arteria mesentérica superior de aproximadamente un 50%. No se observan linfonodos mediastínicos aumentados de tamaño. No se observa derrame pleural ni pericárdico. Árbol traqueo-bronquial principal permeable, con discreto engrosamiento las paredes bronquiales, especialmente para lóbulos inferiores. Enfisema pulmonar centrolobulillar de predominio lóbulos superiores. Foco de condensación en el segmento basal posterior del lóbulo inferior izquierdo. No identifico nódulos pulmonares sospechosos. Esqueleto torácico sin lesiones traumáticas ni infiltrativas.
Impresión: Examen sin evidencias de tromboembolismo pulmonar. Foco de condensación basal posterior izquierdo. Enfisema pulmonar centrolobulillar moderado. Ateromatosis aórtica y de vasos principales